Informe de TC de tórax

Hallazgos:
Árbol tráqueo-bronquial principal permeable. Grandes vasos mediastínicos de trayecto y calibre normal. Catéter de quimioterapia con su extremo distal en vena cava superior. Pulmones bien insuflados, sin sombras de condensación. Se observa pequeño nódulo de 3 mm en el segmento anterior del LSD, y nódulo calcificado de 3mm en el segmento anterior del LSI, ambos sin variación con respecto al estudio previo. No se observa derrame pleural. No se observa linfonodos mediastínicos aumentados de tamaño. Corazón de tamaño normal.

Impresión:
Nodulo pulmonar sin cambios con respecto a estudio previo.